Tomografía computada de tórax
Hallazgos: Pequeños nódulos pulmonares bilaterales, sin cambios . No se observa derrame pleural. El árbol tráqueo bronquial principal se observa permeable. No se observa linfonodos mediastínicos aumentados de tamaño. Cámara cardiaca de tamaño normal. Las estructuras vasculares mediastínicas no presentan alteraciones.
Impresión: Pequeños nódulos pulmonares bilaterales ., estables en tamaño en 3 años de control.